Hallazgos: Árbol traqueo-bronquial principal permeable. Pulmones hipoinsuflados, con artefactos de movimiento respiratorio. Nódulo de 4 mm en el segmento anterior del LSD (imagen 109), no se observa nódulos sospechosos. No se observan imágenes de condensación. Atelectasias en porciones declive de ambos pulmones. Derrame pleural laminar a izquierda. Dilatación de la aurícula izquierda, sin derrame pericárdico. Calcificaciones coronarias. Grandes vasos mediastínicos permeables y de calibre normal. Ateromatosis parcialmente calcificada aórtica. Adenopatía retrocrural derecha de 11 mm. Esqueleto torácico sin lesiones infiltrativas evidentes ni traumáticas. Tiroides aumentada de tamaño, con múltiples imágenes nodulares.
Impresión: Adenopatía retrocrural derecha. Ateromatosis aorto-coronaria. Bocio multinodular. Dilatación de la aurícula izquierda.